TOMOGRAFÍA COMPUTADA DE TÓRAX
HALLAZGOS: Vía aérea principal permeable. No se observa focos de condensación. Nódulos de 5 y 6 mm en los segmentos ápico posterior del lóbulo superior izquierdo y superior del lóbulo inferior izquierdo, ambos para cisurales, de morfología triangular. Imagen quística de 17 mm en segmento anterior del lóbulo superior izquierdo. No se observa derrame pleural. Grandes vasos mediastínicos de calibre conservado. Corazón de tamaño normal. Linfonodos mediastínicos de tamaño normal.
IMPRESIÓN: Nódulos pulmones izquierdos de aspecto benigno.